Informe de TC de tórax
Descripción de hallazgos: Vía aérea principal permeable. No se observa focos de condensación. Las opacidades nodulares peribronquiolares del segmento anterior del lóbulo superior derecho y medial del lóbulo medio han disminuido de tamaño, p.ej., el nódulo principal disminuyó de 15 a 8 mm y otro más pequeño del lóbulo medio ha disminuido de 9 a 7 mm. No han aparecido otros nódulos. No se observa derrame pleural. Aumento difuso de la glándula tiroides, con un nódulo hipodenso a izquierda. Grandes vasos mediastínicos permeables y de calibre normal, placas de ateroma parietales aórticas, algunas calcificadas. Corazón de tamaño normal, no se observa derrame pericárdico. Calcificaciones coronarias. No se observan adenopatías. Reservorio de quimioterapia en pared torácica anterior derecha, con extremo de catéter en vena cava superior. Sin lesiones óseas de carácter agresivo.
Impresión diagnóstica: Disminución de tamaño de los nódulos pulmonares derechos en control. Ateromatosis aortocoronaria. Bocio nodular.